TC de tórax
Hallazgos: Árbol traqueo-bronquial principal permeable. Extensa alteración difusa de la arquitectura pulmonar caracterizada por de retículo, bronquiectasias y bronquioloectasias por tracción y escasas áreas de panal, que se distribuyen con predominio periférico, sin claro gradiente apical basal. Algunas imágenes de impactación mucosa bronquial hacia el lóbulo inferior derecho. Superficies pleurales y pericardio sin alteraciones. Corazón de tamaño normal. Ateromatosis calcificada aórtica y coronarias. Grandes vasos mediastínicos de trayecto y calibre normales. No se observan linfonodos mediastínicos mayores a 10 mm. Esqueleto torácico sin lesiones traumáticas ni infiltrativas evidentes. En imágenes de abdomen superior se observa cálculos en la vesícula.
Impresión: Enfermedad pulmonar difusa fibrosa, con patrón de posible UIP. Ateromatosis aortica y coronaria.